Tomografía computada de tórax

Hallazgos:
Vía aérea principal permeable. No se observa imágenes de condensación. Tenues opacidades en vidrio esmerilado peribroncovasculares centrales bilaterales. No se observa derrame pleural ni neumotórax. Aorta de calibre normal. El tronco de la arteria pulmonar mide 29 mm. Corazón de tamaño normal. Leve cantidad de líquido pericárdico. No se observa linfonodos mediastínicos mayores de 10 mm.

Impresión diagnóstica:
Tenues opacidades en vidrio esmerilado centrales bilaterales, inespecíficas. En contexto clínico de la paciente pudieran corresponder a focos de hemorragia alveolar. Leve derrame pericárdico.